Informe de TC de tórax

Hallazgos:
Vía aérea central permeable. No se observa focos de condensación. Pequeños nódulos pulmonares bilaterales, con el mayor de ellos de 9mm (antes 7 mm) ubicado en la língula (imagen 181), el cual muestra incremento de su tamaño. Los restantes nódulos muestran estabilidad en número y tamaño, p.ej. los nódulos de 6 mm del segmento basal posterior del lóbulo inferior izquierdo (imagen 267), nódulo de 6 mm del segmento apical del lóbulo superior derecho (imagen 80) y otro nódulo de 4mm del segmento posterior del LSD (imagen 124). Superficies pleurales y pericardio sin alteraciones. Corazón de tamaño normal. Calcificaciones en vasos coronarios. Signos de trombosis crónica de la vena braquiocefálica derecha. Restantes vasos mediastínicos de trayecto y calibre conservado. Placas ateromatosas mixtas en aorta en aorta y vasos supraaórticos. No se observa adenopatías mediastínicas, hiliares ni axilares. Esqueleto torácico sin lesiones destructivas evidentes. Cambios degenerativos en columna dorsal. Reservorio de quimioterapia pectoral derecho, con extremo distal del catéter en unión cavo-atrial.

Impresión:
Nódulos pulmonares bilaterales, de naturaleza indeterminada. El nódulo de mayor tamaño muestra incremento de tamaño y los restantes nódulos se mantienen estables. Resto del estudio sin cambios significativos.